Tomografía computada de tórax
Hallazgos: Árbol traqueo bronquial principal permeable. No se observan imágenes de condensación. Pequeños nódulos en los segmentos basal posterior del lóbulo inferior izquierdo, anterior del lóbulo superior izquierdo, posterior del lóbulo superior derecho, lateral del lóbulo medio y superior del lóbulo inferior derecho, estos de hasta 6 mm. Opacidades en bandas en los segmentos posteriores de ambos pulmones, en posible contexto de hipoinsuflación. Quistes pulmonares bibasales de hasta 11 mm, inespecíficos. Corazón de tamaño normal. No se observa derrame pericárdico. Grandes vasos mediastínicos son de trayecto y calibre normales. No se observan linfonodos mediastínicos aumentados de tamaño. Linfonodos cervicales inferiores izquierdos de hasta 10 mm. No se observa derrame pleural. Esqueleto torácico sin lesiones óseas destructivas.
Impresión: Nódulos pulmonares bilaterales de aspecto indeterminado.